Tomografía computada de tórax
Hallazgos: Árbol traqueo-bronquial principal permeable. Sin imágenes de condensación. Dos nódulos sólidos en segmento lingular de 3 y 5 mm, no presentan cambios significativos (imágenes 148 y 150). Nódulo sólido subpleural en el segmento superior del lóbulo inferior derecho (imagen 194), de significativo mayor tamaño, mide de 22 mm (previamente 5 mm). Han aparecido nuevos nódulos, en el segmento anterior del LSD de 4 mm y de 6 mm en el segmento medial del lóbulo medio. Mínimo enfisema centrolobulillar Leve derrame pleural derecho, de mayor cuantía que en el estudio anterior. Pericardio sin alteraciones. Corazón de tamaño normal. Grandes vasos mediastínicos de calibre y trayecto normales. Ateromatosis calcificada aortocoronaria y de troncos supra-aórticos. Placas ateromatosas ulceradas en aorta descendente, sin cambios significativos. Adenopatía hiliar derecha de 25 mm no visible en examen previo. Linfonodos mediastínicos de tamaño normal. Adenopatías paracardíacas estables en tamaño. Esqueleto torácico sin lesiones destructivas ni infiltrativas. Lesión de estirpe lipomatosa subescapular izquierda, sin variaciones. Reservorio de quimioterapia en región pectoral derecha, y catéter con extremo distal en vena cava superior.
Impresión diagnóstica: Nódulos pulmonares de mayor tamaño y número. Adenopatía hiliar derecha. Leve derrame pleural derecho, de mayor cuantía que en estudio anterior.